Tomografía computada de tórax
Hallazgos: Adecuado contraste de arteria pulmonar y ramas principales. No se observa defectos de llene sugerentes de trombos. El tronco de la arteria pulmonar es de calibre normal, mide 28 mm. Corazón de tamaño conservado, con una relación VD-VI menor a 1. Aumento de grosor de las paredes del ventrículo izquierdo. Calcificaciones finas en plano válvula aórtico. Aorta torácica con algunas placas de ateroma parcialmente calcificadas y en troncos supraaórticos. Pequeña saliente de perfil sacular de 5 mm en relación al aspecto lateral izquierdo del arco aórtico. Linfonodos mediastínicos de tamaño normal. Linfonodos hiliares bilaterales de hasta 6 mm. Tráquea y bronquios fuentes permeables. Engrosamiento bilateral de las paredes bronquiales, con algunos fenómenos de impactación mucosa en los lóbulos inferiores. No se observan focos de condensación. Enfisema centrolobulillar y paraseptal bilateral. Algunos pequeños nódulos pulmonares periféricos menores de 4 mm bilaterales, mayores en los lóbulos superiores. Nódulo calcificado derecho, benigno. Banda densa de aspecto cicatricial en el segmento anterior del lóbulo superior derecho. Alteración de la atenuación del parénquima pulmonar con patrón “mosaico”, con algunas zonas hipodensas con menor densidad vascular. Pequeña hernia hiatal por deslizamiento.
Impresión diagnóstica: Examen sin evidencias de tromboembolismo pulmonar. Pequeña dilatación sacular del arco aórtico, inespecífica. Ateromatosis cálcica aórtica y de troncos supraaórticos. Enfisema pulmonar y signos de bronquiolitis constrictiva. Hipertrofia ventricular izquierda.